DESCRIPCIÓN DE HALLAZGOS:
Árbol traqueo-bronquial principal permeable. No se observa focos de condensación ni nódulos pulmonares. Superficies pleurales y pericardio sin alteraciones. Corazón de tamaño normal. Grandes vasos mediastínicos de trayecto y calibre normales. Tejido tímico en el mediastino anterior, posiblemente por hiperplasia. Tiroides aumentada de tamaño, con un pequeño nódulo hipodenso en el lóbulo derecho. No se observan linfonodos mediastínicos aumentados de tamaño. Esqueleto torácico sin alteraciones.

IMPRESIÓN DIAGNÓSTICA:
Sin evidencia de diseminación al tórax. Bocio leve.